Tomografía computada de tórax
Hallazgos: Árbol traqueo-bronquial principal permeable. Moderado derrame pleural izquierdo y leve a derecha, asociado a condensaciones atelectasicas bibasales y lingular. Banda atelectasica subsegmentaria en el lóbulo medio. No se observan nódulos mayores de 5 mm. Leve derrame pericárdico. Corazón de tamaño aumentado. Grandes vasos mediastínicos de trayecto y calibre normales. Ateromatosis cálcica del arco aórtico y arterias coronarias. No se observan linfonodos mediastínicos aumentados de tamaño. Esqueleto torácico sin lesiones traumáticas ni infiltrativas evidentes.
Impresión: Moderado derrame pleural izquierdo y leve a derecha, asociado a focos de condensaciones, de aspecto atelectasicas bibasales y lingular. Cardiomegalia. Leve derrame pericardico. Ateromatosis aortica y coronaria.